Informe de TC de tórax
Hallazgos: Examen técnicamente adecuado, con buena opacificación de la arteria pulmonar y sus ramas. No se observan defectos de llene endovasculares en el árbol arterial pulmonar compatibles con trombos. Tronco de la arteria pulmonar de 21 mm de diámetro. Relación VD/VI < 1. Ambos valores en rango normal. Restantes vasos mediastínicos sin alteraciones. Corazón de tamaño normal. No se observa derrame pericárdico. Árbol traqueo-bronquial principal permeable. Extenso vidrio esmerilado que compromete los segmentos anterior y posterior del LSD, asociado a la presencia de una condensación periférica, de distribución peribronquiovascular a nivel del segmento anterior, sin compromiso endobronquial y signos del angiograma positivo. Estos hallazgos se acompañan de la presencia de adenopatías hiliares ipsilaterales, la mayor de 7 mm en su eje menor, y paratraqueales bilaterales y subcarinales, esta ultima de hasta 12 mm en su eje menor. Enfisema paraseptal bilateral de predominio en los lóbulos superiores. No se observa derrame pleural. Esqueleto torácico sin lesiones óseas destructivas. Discretos cambios degenerativos subsegmnetarios de la columna dorsal.
Impresión: Examen negativo para tromboembolismo pulmonar. Foco de condensación del segmento anterior del LSD, asociado a extenso vidrio esmerilado y adenopatías hiliares y mediastínicas, que pudiera corresponder a un foco inflamatorio. Se sugiere control post tratamiento. Enfisema paraseptal apical bilateral.